TC de tórax

Descripción de hallazgos:
Árbol tráqueo-bronquial principal permeable. Grandes vasos mediastínicos de trayecto y calibre normal. Pulmones bien insuflados, sin imágenes de condensación. Se identifican algunas opacidades reticulares de predominio en las bases, observándose pequeña área de panalización basal derecha. Pequeños quistes aislados apicales subpleurales derechos. Se identifican nódulos sólidos en: Ubicación Tamaño (mm) Segmento anterior lóbulo superior derecho 4 Segmento superior del lóbulo inferior izquierdo 3 (calcificado) Anterior del lóbulo superior izquierdo 5 Língula 4 Segmento lateral del lóbulo medio 5 Segmento lateral del lóbulo medio 3 No se observa derrame pleural. No se observa linfonodos mediastínicos aumentados de tamaño. Corazón de tamaño normal.

Impresión diagnóstica:
Nódulos pulmonares de naturaleza indeterminada. Signos de enfermedad pulmonar intersticial inicial con algunos elementos de fibrosis.